TOMOGRAFÍA COMPUTADA DE TÓRAX
HALLAZGOS: Tráquea y bronquios principales permeables. Escasas opacidades lineales de aspecto atelectásico basal bilateral. No se observan focos de condensación ni nódulos. Grandes vasos de configuración y calibre conservado. Leve ateromatosis aórtica. Corazón de tamaño normal. No se observan linfonodos hiliares o mediastínicos aumentados de tamaño. Venas yugulares, subclavias y vena cava superior permeables.
IMPRESIÓN: Examen sin hallazgos significativos. No se observan signos de trombosis venosa en los segmentos visualizados